Informe de TC de tórax
Hallazgos: Árbol tráqueo-bronquial principal permeable. Grandes vasos mediastínicos de trayecto y calibre normal. Diámetro del tronco de la arteria pulmonar de 19 mm. No se observan imágenes endoluminales sugerentes de trombos en el árbol arterial pulmonar. Pulmones bien insuflados. Tenues opacidades pulmonares en banda en los segmentos basal anteromedial y basal posterior del LII, y en el segmento basal anterior del LID, compatibles con pequeñas atelectasias lineales subsegmentarias. No se observa derrame pleural. No se observa linfonodos mediastínicos aumentados de tamaño. Corazón de tamaño normal.
Impresión: Examen sin hallazgos patológicos.